Descripción de hallazgos:
Árbol traqueo-bronquial principal permeable con algunas secreciones intrabronquiales. Engrosamiento intersticial fibrosante, con signos de panalización y bronquiestasias por tracción, de predominio subpleural basal posterior y superior, mayor a derecha. No se identifican nódulos ni focos de condensación categóricos. Mínimo neumotórax basal anterior derecho y moderado neumomediastino. Dilatación del tronco de la arteria pulmonar, hasta 36 mm de diámetro, Algunas placas ateromatosas aorto-coronarias y de algunos trocos supra-aórticos. No se observa derrame pleural ni pericárdico. Algunas adenopatías subcarinales e hiliares derechas de hasta 20 mm. Esqueleto torácico sin lesiones traumáticas ni infiltrativas evidentes. Incidentalmente se identifica un nódulo tiroídeo hipondeso derecho, mide 13 mm.

Impresión:
Discreto neumotórax basal anterior derecho, con moderado neumomediastino. Signos de enfermedad pulmonar intersticial fibrosante con mayor compromiso a derecha. Signos de hipertensión pulmonar. Adenopatías subcarinales e hiliares derechas, pudieran estar en contexto de enfermedad descrita. Nódulo tiroídeo derecho.